Informe de TC de tórax

Hallazgos:
Árbol tráqueo-bronquial principal permeable. Grandes vasos mediastínicos de trayecto y calibre normal. Pulmones bien insuflados, sin imágenes de condensación ni nódulos. No se observa derrame pleural. No se observa linfonodos mediastínicos aumentados de tamaño. Pequeños linfonodos paracardíacos menor a 4 mm. Corazón de tamaño normal.

Impresión:
Examen sin hallazgos patológicos.